Informe de TC de tórax

Antecedentes:
Control de nódulos pulmonares.

Hallazgos:
Los pequeños nódulos pulmonares visualizados previamente no presentan cambios. El mayor de ellos en el lóbulo superior derecho de 4 mm (imagen 108). No se observan focos de condensación. Banda parenquimatosa de aspecto residual en la base izquierda. No se observa derrame pleural. Aorta torácica y arteria pulmonar de calibre conservado. Algunas placas de calcio en el cayado y arterias coronarias. Corazón de tamaño normal. No se observan adenopatías hiliares o mediastínicas. Linfonodos cervicales inferiores y axilares normales. Estructura ósea sin lesiones destructivas o infiltrativas.

Impresión diagnóstica:
Pequeños nódulos pulmonares sin cambios.